Tomografía computada de tórax
Descripción de hallazgos: Examen técnicamente adecuado, con buena opacificación de la arteria pulmonar y sus ramas. No se observan defectos de llene en el árbol arterial pulmonar compatibles con trombos. Tronco de la arteria pulmonar dilatada, mide 34 mm de diámetro. Cámaras cardiacas de tamaño conservado, con relación VD/VI menor a 1. Leve derrame pericárdico. Ateromatosis aórtica. No se observan linfonodos mediastínicos aumentados de tamaño. Leve derrame pleural izquierdo. No se observa derrame pleural derecho. Árbol traqueo-bronquial principal permeable. No se observa focos de condensación. Nódulos sólidos en lóbulo medio, 6 mm (imagen 118), 4 mm (imagen 126 y 138). Atelectasias bibasales, mayor a izquierda. En el esqueleto torácico no se observan lesiones óseas destructivas. Cambios degenerativos dorsales. Fracturas con signos de consolidación en evolución del quinto y sexto arcos costales anteriores derechos, no desplazadas.
Impresión: Examen sin evidencias de tromboembolismo pulmonar. Leve derrame pleural izquierdo y pericárdico. Nódulos pulmonares derechos, inespecíficos, se sugiere controlar en 6 meses. Ateromatosis aórtica. Dilatación de la arteria pulmonar. Fracturas costales derechas.